TOMOGRAFÍA COMPUTADA DE TÓRAX

DESCRIPCIÓN DE HALLAZGOS:
Árbol traqueobronquial principal permeable. Grandes vasos mediastínicos de calibre y trayecto normal. No se observan focos de condensación. Pequeño nódulo sólido en la periferia del LM (imagen 137) que mide 3 mm, sin cambios. No se observa derrame pleural ni pericárdico. No se identifican adenopatías mediastínicas. Corazón de tamaño normal. No se identifican lesiones óseas traumáticas ni destructivas Pequeña esclerosis ósea, en el arco posterior de la séptima costilla derecha sin cambios en los controles. Secuela de fractura en el segundo arco costal derecho. Reservorio de quimioterapia pectoral derecho con catéter cuyo extremo distal se ubica en la aurícula derecha.

IMPRESIÓN DIAGNÓSTICA:
Nódulo pulmonar en el LM, sin cambios.